HALLAZGOS:
Examen limitado por artefacto de movimiento. Examen técnicamente adecuado, con buena opacificación de la arteria pulmonar y sus ramas. No se observan defectos de llene en el árbol arterial pulmonar compatibles con trombos. Tronco de la arteria pulmonar de 29 mm de diámetro. La aorta ascendente mide hasta 48 mm de diámetro. Placas de ateroma calcificado en arco aórtico y arterias coronarias. Cámaras cardiacas de tamaño aumentado. Linfonodo paratraqueal inferior izquierdo de hasta 12 mm. Derrame pleural bilateral, mayor a derecha. No observo derrame pericárdico. Árbol traqueo-bronquial principal permeable. Foco de vidrio esmerilado en el segmento lingular medial. Nódulo cisural izquierdo de bordes bien definido, que mide 14 mm. Esqueleto torácico con cambios degenerativos multisegmentarios.

IMPRESIÓN DIAGNÓSTICA:
Examen sin evidencias de tromboembolismo pulmonar. Foco de vidrio esmerilado en el segmento lingular medial, de aspecto inespecífico. Nódulo pulmonar izquierdo, de aspecto indeterminado. Cardiomegalia. Derrame pleural bilateral, de mayor cuantía a derecha. Ateromatosis aórtico-coronaria.